TC de tórax

Hallazgos:
Árbol traqueo-bronquial principal permeable. No se observan imágenes de condensación ni derrame pleural. Enfisema de predominio paraseptal asociado a fino retículo subpleural bilateral en los lóbulos inferiores, sin cambios significativos respecto a estudio previo. Disminución en número y tamaño de los pequeños nódulos pulmonares periféricos descritos en examen anterior, a modo ejemplo la mayoría de los nódulos de los lóbulos inferiores han desaparecido, así como el pequeño nódulo del segmento anterior del lóbulo superior derecho. Pequeño nódulo periférico del segmento basal posterior del lóbulo inferior derecho ha disminuido de tamaño, actualmente mide 6 mm (medida 8 mm). La pequeña opacidad nodular del lóbulo superior derecho que se controla no presenta variaciones (imagen 110). Superficie pleural y pericardio sin alteraciones. Grandes vasos mediastínicos de calibre normal. Corazón de tamaño normal. No se observa linfonodos mediastínicos aumentado de tamaño. Esqueleto torácico sin lesiones destructivas. Canastillos intersomáticos de columna cervical inferior.

Impresión diagnóstica:
Enfisema y leve fibrosis sin cambios respecto estudio previo. Disminución del número y tamaño de los pequeños nódulos pulmonares periféricos descritos. Opacidad nodular del lóbulo superior derecho, sin variaciones.